Descripción de hallazgos: Tronco de la arteria pulmonar adecuadamente contrastado y permeable. No se observan defectos de llene compatibles con trombos en sus ramas principales ni segmentarias. Dilatación del tronco de la arteria pulmonar (mide 37 mm) y de las venas pulmonares. Corazón aumentado de tamaño, especialmente a expensas de cavidades izquierdas. No se observan trombos intracavitarios. Grandes vasos mediastínicos de trayecto y calibre normal. Ateromatosis cálcica de la aorta. Árbol traqueobronquial principal permeable. Nódulo pulmonar de 4 mm en el segmento basal posterior del lóbulo inferior izquierdo. Engrosamiento del intersticio peribroncovascular y septal, predominantemente en las bases. Densidades lineales y reticulares escasas de aspecto residual en relación al núcleo del lóbulo superior izquierdo. Derrame pleural laminar bilateral. No se observa linfonodos mediastínicos aumentados de tamaño.
Impresión diagnóstica: Examen negativo para TEP. Signos de congestión pulmonar cardiogénica. Signos sugerentes de hipertensión pulmonar pre y postcapilar. Pequeño nódulo pulmonar izquierdo de aspecto indeterminado. Cardiomegalia. Ateromatosis aórtica.